Tomografía computada de tórax
Descripción de hallazgos: Árbol tráqueo-bronquial principal permeable. Calcificación de las paredes bronquiales bilaterales. Aorta torácica elongada, con múltiples placas de ateroma calcificadas. La aorta ascendente mide 41 mm y la descendente 30 mm. Tronco de la arteria pulmonar mide 37 mm. Pulmones sin imágenes de condensación. Bandas atelectásicas subsegmentarias bibasales. No se observan nódulos mayores de 3 mm. Superficies pleurales normales, No se observa linfonodos mediastínicos aumentados de tamaño. Corazón aumentado de tamaño en forma global, con calcificaciones de los planos valvulares aórtico y mitral, y de arterias coronarias. Leve derrame pericárdico.
Impresión: Cardiomegalia global. Dilatación del tronco de la arteria pulmonar sugerente de hipertensión pulmonar. Leve derrame pericárdico. Dilatación de aorta ascendente. Ateromatosis de aorta y arterias coronarias.